TC de tórax

Hallazgos:
Vía aérea principal permeable. Foco de condensación y atelectasia peribroncovascular en el lóbulo inferior izquierdo y pequeño foco de condensación basal derecho. Pequeño nódulo pulmonar subpleural en segmento apical del lóbulo superior derecho poligonal, que puede corresponder a linfonodo intrapulmonar. Enfisema paraseptal y centrolobulillar de predominio en lóbulos superiores. Banda lineal densa en el ápice del pulmón derecho de aspecto residual. Leve derrame pleural derecho y moderado a izquierda. No se observa neumotórax. Grandes vasos mediastínicos de trayecto y calibre conservados, con algunas placas de ateroma parietales aórticas. Corazón de tamaño conservado. Leve derrame pericárdico. No se observan linfonodos mediastínicos mayores de 10 mm. Cambios post quirúrgicos en esófago distal, con signos de esófago-entero anastomosis. No se observa alteraciones circundantes a la anastomosis. Nódulo hipodenso tiroideo derecho de 13 mm. Cambios degenerativos en la columna dorsal. Fracturas costales.

Impresión:
Focos de condensación en los lóbulos inferiores mayor a izquierda asociado a derrame pleural. Leve derrame pericárdico. Enfisema pulmonar leve. Ateromatosis aórtica. Nódulo tiroideo derecho.